TC de tórax

Hallazgos:
Se logra adecuado contraste a nivel de arteria pulmonar y ramas segmentarias. No se observan defectos de llene sugerentes de trombos. Arteria pulmonar a nivel de la bifurcación de calibre normal, mide 22 mm. Cámaras cardiacas de tamaño normal, sin desviación de septo y con relación VD/VI menor a 1. Árbol tráqueo-bronquial principal permeable. Grandes vasos mediastínicos de trayecto y calibre normal. Pulmones bien insuflados. Se observa foco de condensación -atelectásico en la língula, de aspecto secuelar, asociado a dilataciones bronquiales. No se observa derrame pleural. Pequeños linfonodos mediastínicos. Linfoadenopatías axilares, cervicales bajas y a nivel de tronco celíaco e hilio hepático, de naturaleza indeterminada.

Impresión:
Examen negativo para tromboembolismo pulmonar.